Tomografía computada de tórax
Hallazgos: Árbol traqueo-bronquial principal permeable. Bandas atelectásicas en ambos lóbulos inferiores. Banda atelectásica de aspecto cicatricial asociada a bronquiectasias en el segmento superior del lóbulo inferior izquierdo, sin cambios. Múltiples nódulos pulmonares bilaterales, sin cambios significativos de (a modo de ejemplo imágenes 86, 157, 160, 178, 202, 214, 224, 230, 240, 265 y 271), el mayor mide 6 mm y se ubica en segmento basal posterior del lóbulo inferior derecho. Opacidad nodular triangular de 7 mm en segmento basal posterior izquierdo, que puede corresponder a un linfonodo intrapulmonar, tampoco muestra cambios de tamaño, No han aparecido nuevos nódulos pulmonares. Enfisema paraseptal leve y trazas de enfisema centrolobulillar. Bula subpleural adyacente a la cisura mayor izquierda y quistes aéreos contiguos, sin cambios. No se observa derrame pleural ni pericárdico. Corazón de tamaño normal. Grandes vasos mediastínicos de calibre y trayecto conservados. Ateromatosis parcialmente calcificada en la aorta y troncos supra aórticos. No se observan linfonodos mediastínicos aumentados de tamaño Esqueleto torácico sin lesiones traumáticas ni infiltrativas evidentes. Reservorio de quimioterapia en región pectoral izquierda, con extremo distal del catéter en vena innominada. Pequeña hernia hiatal por deslizamiento. Nódulos tiroideos hipodensos bilaterales.
Impresión: Nódulos pulmonares bilaterales, sin cambios. Enfisema pulmonar leve. Ateromatosis aortica y de vasos supraaórticos. Nódulos tiroideos bilaterales.